TC DE TÓRAX
HALLAZGOS: Árbol traqueobronquial principal permeable. Derrame pleural bilateral leve asociado a atelectasias pasivas en las porciones declives. Leve enfisema centrolobulillar de predominio apical. No se observan nódulos sospechosos. Corazón de tamaño normal. Pericardio sin alteraciones. Grandes vasos mediastínicos de trayecto y calibre normales. Múltiples adenopatías axilares bilaterales, cervicales bajas, mediastínicas, hiliares bilaterales y retrocrurales. Lesión focal osteolítica expansiva del arco lateral de la quinta costilla derecha. Alambres de toracotomía en línea media continuos. Vía venosa central izquierda con extremo en la vena braquiocefálica izquierda. Imagen sugerente de nódulo tiroideo del lóbulo izquierdo, se sugiere evaluar con ecografía.
IMPRESIÓN DIAGNÓSTICA: Múltiples adenopatías en ubicaciones descritas, considerar origen neoplásico. Derrame pleural bilateral leve asociado a atelectasias subsegmentarias pasivas. Lesión focal osteolítica del arco lateral de la quinta costilla derecha de comportamiento imagenológico indeterminado. Imagen sugerente de nódulo tiroideo del lóbulo izquierdo, se sugiere evaluar con ecografía.